Descripción de hallazgos:
Examen técnicamente adecuado, con buena opacificación de la arteria pulmonar y sus ramas. No se observan defectos de llene en el árbol arterial pulmonar compatibles con trombos. Tronco de la arteria pulmonar de 24 mm de diámetro. Cámaras cardiacas de tamaño conservado, con relación VD/VI < 1. Grandes vasos mediastínicos sin alteraciones. Placa ateromatosa calcificada en el arco aortico. No se observan linfonodos mediastínicos aumentados de tamaño. Superficies pleurales y pericardio sin alteraciones. Tráquea y bronquios principales permeables. El bronquio para el segmento basal posterior derecho se oblitera por una masa adyacente, aunque se observa permeable a distal. Múltiples nódulos pulmonares de aspecto sólido, algunos cavitados, comprometiendo todos los lóbulos, el mayor de ellos en el segmento posterior del LII, que mide 30 mm. En relación al examen del 2013, han aumentado de tamaño y son más numerosos. Esqueleto torácico sin lesiones traumáticas ni infiltrativas evidentes.

Impresión:
Examen sin evidencias de tromboembolismo pulmonar. Multiples nodulos pulmonares bialterales, en mayor numero y de mayor tamaño que en examen del 2013, compatibles con implantes secundarios.